Hallazgos:
Se obtiene adecuado contraste de la arteria pulmonar y sus ramas. Tronco de arteria pulmonar de calibre normal, mide 2,3 cm. No se observan defectos de llenado intraluminales sugerentes de trombos. Relación VD/VI menor a 1. Persiste el compromiso pulmonar intersticial, sin variaciones significativas. No se observan signos de condensación. No se observa derrame pleural. Tráquea y bronquios principales permeables. Grandes vasos y corazón de calibre y configuración normal. No se observan linfonodos hiliares o mediastínicos aumentados de tamaño. Dilatación esofágica.

Impresión diagnóstica:
Examen negativo para tromboembolismo pulmonar. Enfermedad pulmonar intersticial relacionada con colagenopatía. Dilatación esofágica.